Informe de TC de tórax
Hallazgos: Árbol tráqueo-bronquial principal permeable. No se observa imágenes de condensación. Enfisema centroacinar y paraseptal en los lóbulos superiores. Retículo intralobulillar y patrón septal de distribución periférica en el eje axial, el cual presenta un gradiente ápico-basal. Se asocia a bronquiectasias y bronquiolectasias por tracción, las cuales son más evidentes en las regiones basales. No se observa áreas de panalización. Nódulo pulmonar de 6 mm en el segmento posterior del lóbulo superior derecho (imagen 147) y nódulo de 8 mm en el segmento apical del lóbulo superior derecho (imagen 127). No se identifica derrame pleural. Corazón de tamaño normal. Pericardio sin alteraciones. Grandes vasos mediastínicos de trayecto y calibre conservado. Placas de ateroma parcialmente calcificadas en aorta ascendente, arco aórtico y aorta descendente, en esta última de superficie irregular. Se observa también placas de ateroma en los troncos supraaórticos y arterias coronarias. No se identifica linfonodos mediastínicos mayores de 10 mm. Algunos linfonodos hiliares bilaterales de hasta 9 mm. No se observa lesiones óseas traumáticas ni destructivas en el esqueleto torácico.
Impresión diagnóstica: Enfisema asociado a fibrosis pulmonar. Nódulos pulmonares derechos de naturaleza indeterminada. Linfonodos hiliares levemente aumentados de tamaño. Ateromatosis aórtica, de vasos supraaórticos y coronaria.